Tomografía computada de tórax
Descripción de hallazgos: Examen técnicamente adecuado, con buena opacificación de la arteria pulmonar y sus ramas. No se observa defectos de llene en el árbol arterial pulmonar que sugieran trombos. Tronco de la arteria pulmonar de 28 mm de diámetro. Cámaras cardiacas de tamaño conservado, con relación VD/VI < 1. Grandes vasos mediastínicos sin alteraciones. Ateromatosis aórtica y coronaria. No se observan linfonodos mediastínicos aumentados de tamaño. Adenopatías hiliares pulmonares derechas de hasta 13 mm. Superficies pleurales y pericardio sin alteraciones. Árbol traqueo-bronquial principal permeable. Escasas bronquiectasias basales bilaterales con contenido aéreo. Pulmones sin imágenes de condensación ni nódulos mayores de 5 mm. Atelectasias subsegmentarias en segmento basales posteriores de ambos lóbulos inferiores. Algunas opacidades pulmonares subpleurales en la língula y en el segmento basal anteromedial del lóbulo inferior izquierdo, adyacentes a secuelas de fracturas costales. Esqueleto torácico sin lesiones infiltrativas evidentes. Cambios degenerativos vertebrales dorsales multisegmentarios, con osificación del ligamento común anterior. Secuelas de fractura de arcos costales anteriores de la 5ª a la 9ª costillas. Pequeña hernia hiatal. Sobredistensión vesicular, puede deberse a ayuno prolongado entre otras posibilidades.
Impresión diagnóstica: Examen sin evidencias de tromboembolismo pulmonar. Escasas bronquiectasias basales bilaterales. Ateromatosis aortocoronaria. Secuelas de fracturas de arcos costales anteriores izquierdos.